INFORME DE TC DE TÓRAX

HALLAZGOS:
Árbol tráqueo-bronquial principal permeable. Pulmones hiperinsuflados con alteración de su estructura debido a extenso enfisema paraseptal y centrolobulillar con bulas en ambos ápices la mayor a derecha de hasta 95 mm. Masa con densidad de partes blandas de aspecto neoplasico en el segmento anterior del lóbulo superior derecho que mide 51 x 53 x 72 mm en sus diámetros transverso, anteroposterior y craneocaudal respectivamente, con captación de contraste de forma heterogénea principalmente en la periferia. La masa descrita impresiona contacta extensamente la superficie pleural anterolateral sin signos categóricos de invasión de la pared torácica. No se observan otras imágenes de condensación ni nódulos mayores de 4 mm. Engrosamiento pleural focal en aspecto posterior del tercio superior del hemitórax izquierdo que mide hasta 5 mm sin cambios respecto a estudio previo. No se identifican otros engrosamientos pleurales ni derrame pleural. Corazón de tamaño normal. Pericardio sin alteraciones. Tronco de la arteria pulmonar de calibre normal, mide hasta 24 mm. Ateromatosis cálcica aórtica. Adenopatías hiliar derecha de 18 mm y paratraqueal inferior derecha de 12 mm. No se identifican otros linfonodos mayores de 10 mm. Esqueleto óseo torácico sin lesiones traumáticas ni infiltrativas evidentes. En cortes de abdomen se observa zona hipervascular en segmento periférico en lóbulo hepático derecho que puede corresponder a diferencia transitoria de atenuación hepática. Nódulo suprarrenal izquierdo de 10 mm de diametro, de aspecto sospechoso.

IMPRESIÓN:
Neoplasia broncogénica de lóbulo superior derecho. Adenopatías hiliares derechas y paratraqueales inferiores derechas. Nódulo suprarrenal izquierdo de aspecto sospechoso, se sugiere complementar estudio con PET CT. Enfisema pulmonar severo con bulas apicales bilaterales. Placa pleural izquierda sin cambios. Ateroesclerosis aórtica.